Hallazgos: Ya no se observan los nódulos que se visualizaron en el lóbulo inferior izquierdo, sólo persiste un pequeño nódulo ubicado en la cisura mayor a izquierda, sin cambios y ha disminuido de volumen el nódulo que se ubica en el lóbulo superior derecho, que no mide más de 3 mm. No se han agregado otros nódulos. Escasas imágenes en vidrio esmerilado en el lóbulo inferior izquierdo, inespecíficas. No se observan signos de compromiso intersticial. Superficies pleurales normales. Grandes vasos de configuración y calibre normal. Corazón sin alteraciones. Persisten sin variaciones significativas las lesiones litico- escleróticas costales derechas y vertebrales dorsales.